TC de tórax

Antecedentes clínicos:
Ca de recto en control. Se dispone de tomografía computada previa del 20 de agosto del 2018 para comparar.

Hallazgos:
Tráquea y bronquios de calibre normal, permeables. Granulomas calcificados de 5 y 7 mm en lóbulo inferior izquierdo, sin cambios. No se han agregado lesiones nodulares pulmonares ni áreas de condensación. No hay evidencias de derrame pleural. Corazón de tamaño normal. Calcificación en arterias coronarias. Arteria pulmonar de calibre conservado. Aorta de calibre y trayecto normales, con placas de ateroma calcificadas en el cayado. Catéter yugular derecho con extremo distal en la unión cavo atrial. No se han agregado adenopatías en mediastino. Persisten linfonodos calcificados, sin cambios. No se identifican lesiones óseas destructivas.

Impresión:
Examen sin evidencias de diseminación en el tórax.